INFORME DE TC DE TÓRAX

HALLAZGOS:
Árbol traqueo-bronquial principal permeable. No se observa imágenes de condensación. Pequeño nódulo de 3 mm en segmento apical del lóbulo superior derecho (imagen 97), no visible en el estudio previo. No se observa nódulos de aspecto sospechoso. Atelectasias subsegmentarias basales posteriores bilaterales de lóbulos inferiores y la língula. Superficies pleurales sin alteraciones. No se observa derrame pleural. Corazón aumentado de tamaño de forma global. Calcificación de vasos coronarios. No se identifican derrame pericárdico. Dispositivo de marcapasos en la región pectoral izquierda, con el extremo distal de los electrodos en orejuela derecha, tercio apical del VD y pared lateral del VI. Grandes vasos mediastínicos de calibre y trayecto normales. Placas ateromatosas cálcicas aórticas. Adenopatía paratraqueal inferior derecha de 11 mm, sin cambios. Esqueleto torácico sin lesiones aspecto agresivo. Espondilosis dorsal y cambios degenerativos discales multisegmentarios. Secuela de fractura del tercio proximal del cuerpo esternal. Pequeña hernia de la línea alba supraumbilical con contenido adiposo, sin signos de complicación.

IMPRESIÓN:
Examen sin evidencia de neumonía. Cardiomegalia. Ateromatosis cálcica aortocoronaria.